Tomografía computada de tórax

Hallazgos:
Vía aérea principal permeable. Compromiso pulmonar bilateral de similar extensión que el estudio previo, principalmente a expensas de los lóbulos superiores. La mayoría de los focos de vidrio esmerilado han evolucionado opacidades reticulares y bronquiolectasias por tracción, esto último, mayor en los lóbulos inferiores. En las zonas de compromiso se observa disminución de volumen. No se han agregado focos de condensación o signos inflamatorios de la vía aérea distal. No se observa derrame pleural ni pericárdico. Corazón de tamaño normal, con cambios postrevascularización miocárdica. Ateromatosis coronaria y valvular aórtica, sin cambios. El tronco de la arteria pulmonar mide 30 mm (antes 28 mm). Restantes grandes vasos mediastínicos de calibre normal. Ateromatosis aórtica y de vasos supraaórticos. Adenopatías hiliares bilaterales de hasta 14 mm, sin cambios, y menor tamaño de la adenopatía paraaórtica, actualmente mide 12 mm. Engrosamiento parietal esofágico inferior asociado a adenopatías circundantes, sin cambios significativos. No se observan lesiones óseas de aspecto agresivo. Hígado de forma normal, con hipertrofia del caudado, sin cambios.

Impresión diagnóstica:
Control de neumonía covid con imágenes que sugieren evolución una etapa proliferativa del daño alveolar. Leve dilatación de la arteria pulmonar. Resto del estudio sin cambios.